TC DE TÓRAX
DESCRIPCIÓN DE HALLAZGOS: Signos de neumonectomía derecha, con moderado hidroneumotórax tabicado, con presencia de burbujas de gas en su interior. Resección del bronquio principal derecho a nivel de su origen, sin signos de comunicación con la cavidad pleural. No se observan colecciones burbujas aéreas adyacentes a la resección del bronquio principal derecho. Elementos de sutura a este nivel. Adyacente a la región hiliar derecha se observa una imagen con densidad intermedia y tejido adiposo que contacta con la superficie mediastínica, a modo de cobertura del área operatoria. Árbol traqueo-bronquial principal izquierdo permeable. No se observan imágenes de condensación ni nódulos. Superficies pleurales izquierdas sin alteraciones. Corazón de tamaño normal. Leve derrame pericárdico. Grandes vasos mediastínicos de trayecto y calibre normales. No se observan linfonodos mediastínicos aumentados de tamaño. Esqueleto torácico sin lesiones traumáticas ni infiltrativas evidentes. Resección parcial de la cuarta costilla derecha. Catéter yugular derecho, con extremo en la vena innominada. En la pared torácica derecha se observa un importante aumento de volumen con densidad líquida en relación al plano del músculo serrato, de hasta 4,5 cm de grosor, que se relaciona en la parte más alta con el área de resección costal.
IMPRESIÓN: Neumonectomía derecha Moderado hidroneumotórax tabicado. Colección de la pared torácica derecha. Leve derrame pericárdico.